Tomografía computada de tórax
Hallazgos: Adquisición en expiración. Vía aérea principal permeable. Marcado ascenso del hemidiafragma izquierdo, con atelectasia de los segmentos basales del lóbulo inferior ipsilateral. No se observa focos de condensación ni nódulos pulmonares sospechosos. No se observa derrame pleural. Grandes vasos mediastínicos de calibre conservado, con placas de ateroma calcificadas parietales aórticas. Corazón de tamaño normal. Linfonodos mediastínicos de tamaño normal.
Impresión: Ascenso diafragmático izquierdo asociado a atelectasia parcial del lóbulo inferior, que pudiera estar dado por parálisis diafragmática. Ateromatosis cálcica aórtica.